Descripción de hallazgos:
Examen técnicamente adecuado, con buena opacificación de la arteria pulmonar y sus ramas. No se observa defectos de llene en el árbol arterial pulmonar compatibles con trombos. Tronco de la arteria pulmonar de 29 mm de diámetro. Cámaras cardiacas de tamaño normal, con relación VD/VI menor a 1. Aorta torácica de calibre normal. No se observan linfonodos mediastínicos aumentados de tamaño. Leve derrame pleural a izquierda y laminar derecho. Árbol traqueo-bronquial principal permeable. Focos de vidrio esmerilado, bilateral, parcheados, confluentes y de relleno alveolar en el lóbulo medio y lóbulo superior derecho. Discreto engrosamiento septal apical, más evidente a izquierda. Atelectasia parcial de los lóbulos inferiores. Esqueleto torácico sin lesiones.

Impresión diagnóstica:
Examen sin evidencias de tromboembolismo pulmonar. Imágenes de vidrio esmerilado y relleno alveolar pulmonares derechas,, inespecíficas. Leve derrame pleural izquierdo.